Informe de TC de tórax

Hallazgos:
Árbol traqueobronquial principal permeable, con algunas secreciones en tercio superior de la tráquea. No se identifica focos de condensación ni nódulos sospechosos. Linfonodo cisural izquierdo de 5 mm. No se observa derrame pleural ni pericárdico. Grandes vasos mediastínicos permeables. Mínima ateromatosis calcificada en aorta descendente. Linfonodo retrocrural izquierdo de 10 mm. No se identifica otras adenopatías mediastínicas ni hiliares. Adelgazamiento parietal y dilatación de la región apical del VI. Stent en arteria coronaria DA. El estudio con ventana ósea muestra fracturas antiguas de los arcos posteriores de la 3ra a la 11va costilla izquierda y de la 4ta a la 8va costilla derecha y acuñamiento anterior de los cuerpos vertebrales de T8 y T11 compatible con fractura por aplastamiento. Pequeños nódulos tiroideos bilaterales.

Impresión:
Secuelas de aspecto isquémico en VI. Linfonodo retrocrural izquierdo levemente aumentado de tamaño, inespecífico. Ateromatosis aórtica. Pequeños nódulos tiroideos.